TC DE TÓRAX

DESCRIPCIÓN DE HALLAZGOS:
Árbol traqueobronquial principal permeable. Parénquima pulmonar sin imágenes de condensación ni nódulos mayores de 5 mm. Nódulo subpleural en el segmento basal lateral del lóbulo inferior izquierdo (imagen 192), uno paracisural izquierdo (imagen 108) y otro adosado en el lóbulo superior derecho (imagen 72), todos de morfología triangular y que pueden corresponder a linfonodos intrapulmonares. Superficie pleural y pericardio sin alteraciones. Corazón de tamaño normal. Grandes vasos mediastínicos de trayecto y calibre normales. Escasas placas calcificadas en aorta descendente No se observa linfonodos mediastínicos aumentados de tamaño. No se aprecia lesiones óseas traumáticas ni destructivas evidentes en el esqueleto torácico. Calcificación en al lecho vesicular.

IMPRESIÓN DIAGNÓSTICA:
Leve ateromatosis aórtica.